TC DE TÓRAX
HALLAZGOS: Árbol traqueo-bronquial principal permeable. Nódulos pulmonares bilaterales menores de 4 mm, sin cambios. El nódulo sólido del segmento basal posterior del lóbulo inferior izquierdo (imagen 202), mide 4 mm, no presenta cambios. No han aparecido nuevos nódulos. Retículo subpleural bilateral sin cambios significativos. Discreto aumento de la fibrosis cortical periosteofitos en el lobulo inferior derecho. Superficies pleurales y pericardio sin alteraciones. Corazón de tamaño normal. Grandes vasos mediastínicos de trayecto y calibre normales. Ateromatosis aórtica. Persiste la leve dilatación de las arterias bronquiales. No se observan linfonodos mediastínicos aumentados de tamaño. Reservorio de quimioterapia en región pectoral derecha con extremo distal en vena cava superior. Esqueleto torácico sin lesiones infiltrativas evidentes. Nódulos tiroides bilaterales de hasta 10 mm, sin cambios. Lesión de estirpe lipomatosa en la pared costal derecha, sin cambios.
IMPRESIÓN DIAGNÓSTICA: Control de cáncer de colon operado, con pequeño nódulos pulmonares estables en tamaño. Fino retículo periférico bilateral, sugerente de enfermedad pulmonar difusa, estable. Resto sin cambios.